HALLAZGOS:
No se observan defectos de llenado en el territorio vascular pulmonar. El tronco de la arteria pulmonar principal mide 27 mm. Corazón de tamaño normal. La relación ventrículo derecho - ventrículo izquierdo es menor de 1. La aorta ascendente mide 41 mm. y la aorta descendente 28 mm. Ascenso gástrico por la región posterior del mediastino. Llama la atención un edema difuso del tejido adiposo mediastínico alrededor de la aorta, y los vasos supraaórticos, lo que no estaba presente en estudio previo post operatorio. No se observan colecciones definidas. Moderado engrosamiento de las paredes vasculares y edema perivascular. Vía venosa en vía innominada. Tráquea y bronquios permeables y de calibre normal. Bandas atelectásicas basales derechas. Leve derrame pleural derecho sin signos de loculación.

IMPRESIÓN DIAGNÓSTICA:
Sin evidencias de tromboembolismo pulmonar. Edema mediastínico que no estaba presente en estudio previo y sugiere una mediastinitis. Leve derrame pleural derecho. Leve dilatación de aorta ascendente.